TOMOGRAFÍA COMPUTADA DE TÓRAX

Antecedente clínico: Nódulo pulmonar en control. Tabáquico. Tráquea y bronquios principales permeables. Los nódulos pulmonares menores de 3 mm del lóbulo superior derecho y lóbulo medio en control no han variado (imagen 143, 207). Corazón de tamaño normal. Grandes vasos mediastínicos de trayecto y calibre normales. El tronco de la arteria pulmonar mide 27 mm. Aorta con placas calcificadas y no calcificadas. No se observan linfonodos mediastínicos aumentados de tamaño. Espondilosis dorsal. Nódulos tiroideos bilaterales, el mayor a derecha de 15 mm.

IMPRESIÓN DIAGNÓSTICA:
Nódulos pulmonares de aspecto benigno. Nódulos tiroideos. Ateromatosis aórtica.